Descripción de hallazgos:
Árbol traqueo-bronquial principal permeable. Pulmones adecuadamente insuflados, sin imágenes de condensación ni nódulos. Superficies pleurales y pericardio sin alteraciones. Corazón de tamaño normal. Grandes vasos mediastínicos de trayecto y calibre normales. No se observan linfonodos mediastínicos aumentados de tamaño. Tiroides de aspecto normal. Esqueleto torácico sin lesiones traumáticas ni infiltrativas evidentes. Espondilosis dorsal. Como hallazgo incidental se identifica un quiste de aspecto simple renal derecho.

Impresión diagnóstica:
Examen sin evidencias de diseminación en tórax de tumor primario.